Tomografía computada de tórax

Hallazgos:
Vía aérea principal permeable, con leve engrosamiento de sus paredes. Impactaciones mucosas de la vía aérea periférica. No se observa focos de condensación. Nódulo pulmonar lingular de 6 mm (imagen 207). Pequeños nódulos de 3 mm en el segmento apical del lóbulo superior derecho (74) y basal anterior del lóbulo inferior derecho (227). Leve a moderado enfisema pulmonar paraseptal y centrolobulillar. Tenues densidades micronodulares periféricas de predominio en lóbulos superiores, compatibles con bronquiolitis en relación con hábito tabáquico. No se observa derrame pleural. Engrosamiento pleural apical bilaterales. Grandes vasos mediastínicos permeables y de calibre conservado. Corazón de tamaño normal, no se observa derrame pericárdico. Linfonodos cervicales inferiores derechos y mediastínicos paratraqueales inferiores izquierdos, subcarinales, hiliares y axilares bilaterales aumentados de tamaño hasta 15 mm en la región subcarinal. Esclerosis parcial del cuerpo vertebral L2.

Impresión:
Adenopatías cervicales inferiores derechas, mediastínicas e hiliares bilaterales. Pequeños nódulos pulmonares bilaterales de naturaleza indeterminada. Moderado enfisema pulmonar. Esclerosis del cuerpo vertebral L2.